Descripción de hallazgos: Árbol tráqueo-bronquial principal permeable, con pequeño divertículo en bronquio fuente izquierdo, sin cambios. Pulmones bien insuflados, sin imágenes de condensación ni nódulos sospechosos. No se observa derrame pleural ni neumotórax. No se observa linfonodos mediastínicos aumentados de tamaño. Grandes vasos mediastínicos de trayecto y calibre normal. Corazón de tamaño normal.
Impresión: Examen sin hallazgos significativos.